TC de tórax
Descripción de hallazgos: Aorta torácica de calibre conservado, sin imágenes parietales espontáneamente hiperdensas ni flap de disección. Presenta algunas placas de ateroma parcialmente calcificadas en el arco. Origen de los troncos supraaórticos, tronco celiaco, arteria mesentérica superior y arterias renales permeables. Tronco de la arteria pulmonar de calibre normal. Corazón de tamaño normal. Calcificaciones en arterias coronarias. Linfonodos mediastínicos de tamaño normal. Vía aérea principal permeable. No se observan focos de condensación. Mínimo enfisema centrolobulillar bilateral en los lóbulos superiores. Nódulos pulmonares bilaterales sólidos, el mayor de 13 mm en el segmento basal anterior del lóbulo inferior derecho. Fenómenos atelectásicos en língula y lóbulos inferiores. No se observa derrame pleural ni neumotórax. Pequeña hernia diafragmática posterior bilateral, con contenido adiposo.
Impresión: Examen sin evidencias de síndrome aórtico agudo. Nódulos pulmonares bilaterales de naturaleza indeterminada. Mínimo enfisema pulmonar. Ateromatosis cálcica aórtica y coronaria.